TC de tórax

Hallazgos:
Lesión sólida hiliar derecha infiltrativa, que mide aproximadamente 50 x 34 en sus ejes mayores, homogénea, hipovascular, que infiltra el bronquio para el lóbulo medio y la arteria pulmonar derecha en su bifurcación, con mayor compromiso de su rama para el lóbulo medio. También determina disminución de calibre de la vena pulmonar superior derecha y se extiende a través de la región subcarinal al mediastino. Resto del árbol tráqueo-bronquial principal permeable. Atelectasia del lóbulo medio. Imagen de relleno alveolar periférica en el segmento basal lateral del lóbulo inferior derecho. Bandas fibróticas apicales bilaterales. Enfisema centrolobulillar y paraseptal bilateral moderado. No se observa nódulos pulmonares. Derramen pleural derecho leve. Corazón de tamaño normal. Pericardio sin alteraciones. Grandes vasos mediastínicos de trayecto y calibre normal. Dilatación de arterias bronquiales hasta 3,4 mm. Calcificaciones parietales aórticas. Múltiples adenopatías supraclaviculares, paratraqueal bajo derecho e hiliares derechos. Lesiones osteolíticas de la apófisis transversa derecha de T1, del cuerpo vertebral T2, de la apófisis tranversa izquierda de T9 y cuerpo de T12.

Impresión:
Lesión hiliar derecha infiltrativa, de aspecto neoplásico, con extensión al lóbulo medio y mediastino, según lo descrito. Condensación en el lóbulo inferior derecho, que puede corresponder a foco neumónico o neoplásico. Múltiples adenopatías mediastínicas e hiliares. Lesiones líticas de columna dorsal, metastásicas. Leve enfisema pulmonar. Dilatación de arterias bronquiales. Ateromatosis aórtica.